Informe de TC de tórax

Hallazgos:
Vía aérea central permeable. Pulmones poco insuflados, opacidades centrolobulillares de predominio lóbulos superiores. Hay trazas de enfisema. Atelectasia pasiva parcial de lóbulos inferiores. Derrame pleural bilateral de leve cuantía, sin nódulos o masas pleurales evidentes. Silueta cardíaca de tamaño normal. Ganglio calcificado en la región paratraqueal derecha residual. Aorta torácica con calcificación parietal moderada. Sonda enteral por esófago torácico con extremo distal a nivel gástrico. Leve enfisema subcutáneo en la pared torácica. Colapso flexo compresivo del cuerpo vertebral T10, acuñamiento parcial de T12 y L1, consistentes con fracturas osteoporóticas no recientes.

Impresión:
Signos de bronquiolitis infecciosa. Derrame pleural bilateral leve. Ateromatosis aortocoronaria. Escaso enfisema de parte blandas torácicas bilateral. Fracturas flexos compresivas dorsales no recientes.